Tomografía computada de tórax

Hallazgos:
Árbol tráqueo-bronquial principal permeable, con tubo de endotraqueal a nivel de la carina, asociado a algunas burbujas aéreas a nivel del mediastino superior y anterior. Grandes vasos mediastínicos de trayecto y calibre normal. Neumotórax laminar bilateral. No se observa derrame pleural. Condensaciones segmentarias basales posteriores bilaterales. No se observa linfonodos mediastínicos aumentados de tamaño. Corazón de tamaño normal.

Impresión:
Neumotórax laminar bilateral. Signos de neumomediastino superior y anterior de escasa cuantía. Condensaciones segmentarias basales posteriores bilaterales.